HALLAZGOS:
Reservorio de quimioterapia en región subclavicular izquierda con su extremo distal en vena cava superior. Árbol tráqueo-bronquial principal permeable. Estructuras vasculares mediastínicas sin alteraciones. No se observa linfonodos mediastínicos aumentados de tamaño. Los pequeños nódulos pulmonares bilaterales, han disminuido de tamaño con respecto a TAC previo. Algunos de los segmentos basales han desaparecido. No se han sumado nuevos nódulos pulmonares. Cámaras cardíacas de tamaño normal.

IMPRESIÓN DIAGNÓSTICA:
Control de nódulos pulmonares, la mayoría estables en comparación a TC previo.